Informe de TC de tórax

Hallazgos:
Árbol tráqueo bronquial principal permeable. Parénquima pulmonar. No observo foco de condensación ni masas pulmonares, discretos fenómenos hipoventilatorios basales posterior bilateral, gravitatorio dependientes. No se observa derrame pleural. La aorta torácica es de calibre normal, observo algunas calcificaciones muy finas a nivel del istmo, no hay calcificaciones en el arco aórtico. Calcificación moderada a severa del plano valvular aórtico y en las arterias coronarias. Corazón de tamaño normal, no observo derrame pericárdico. No observo adenopatías mediastínicas.

Impresión:
No observo calcificaciones significativas en el arco aórtico. Moderadas calcificaciones en el plano valvular aórtico, sugerente de estenosis aórtica. Ateromatosis calcificada de las arterias coronarias.